Informe de TC de tórax
Descripción de hallazgos: La vena cava superior, las venas yugulares, subclavias y ambos troncos venosos son permeables de normal calibre, sin lesiones parietales ni ocupación luminal. La vena cava inferior, y sus tributarias abdominales son permeables, aurícula derecha es amplia y permeable. Arteria pulmonar de calibre normal sin evidencia tromboembolismo. Aorta torácica de calibre conservado, troncos supraaórticos permeables. A esta modalidad estudio la pared torácica no muestra alteraciones, y la alteración descrita en ecografía reciente no tiene representación. No hay derrame pleural ni pericárdico. Leve calcificación de arteria coronaria izquierda. Incidentalmente se observa un quiste renal izquierdo simple.
Impresión: Estudio angiográfico de vena cava superior e inferior dentro de límites normales. Ateromatosis cálcica coronaria.